Informe de TC de tórax

Hallazgos:
Vía aérea central permeable. Pulmones adecuadamente insuflados, sin focos de condensación. No han aparecido nuevos nódulos pulmonares. No se identifica derrame pleural ni neumotórax. Corazón de tamaño normal. Pericardio fino, sin derrame. Calcificaciones coronarias. Grandes vasos mediastínicos de calibre y trayecto normales. Finas placas calcificadas parietales en arco aórtico y subclavia derecha. Reservorio de quimioterapia, parcialmente visualizado, en región pectoral derecha con extremo distal del catéter en vena cava superior. No se observan adenopatías mediastínicas, hiliares ni axilares. Linfonodo epipericárdico derecho de 6 mm, sin cambios. Imágenes escleróticas en el 5° arco costal izquierdo, sin cambios respecto a estudios previos. Nódulos tiroideos hipodensos bilaterales, el derecho con pequeñas calcificaciones en su espesor, sin cambios. Lesión fusiforme de estirpe lipomatosa en espesor del músculo serrato anterior derecho, que no ha variado.

Impresión:
Ateromatosis aórtica, supraaórtica y coronaria. Nódulos tiroideos bilaterales sin cambios.